Tomografía computada de tórax
Hallazgos: Corazón aumentado de tamaño. Relación VD/VI menor a 1. Adecuada opacificación del tronco de la arteria pulmonar, que mide 27 mm. No se observan defectos de llenado sugerentes de trombos hasta ramas segmentarias. Grandes vasos mediastínicos de calibre normal. La aorta ascendente mide 35 mm y la descendente 27 mm. Esta última se observa muy tortuosa, con una angulación de alrededor de 90° cerca de su llegada al abdomen. No se observa derrame pericárdico. Árbol tráqueo-bronquial principal permeable. Atelectasias segmentarias basales posterior y anterior del LID, y subsegmentaria basal posterior y anteromedial del LII. No se observa derrame pleural. No se observa linfonodos mediastínicos aumentados de tamaño. Escoliosis dorsal media con elementos rotacionales de convexidad derecha. Material metálico de osteosíntesis en los elementos posteriores de L1.
Impresión diagnóstica: Examen sin evidencian de TEP.